INFORME DE TC DE TÓRAX
HALLAZGOS: Tráquea y bronquios principales permeables. Condensación atelectásica de lóbulos inferiores en relación a moderado derrame bilateral, que no se ha modificado significativamente respecto a estudio previo. No observo áreas de encapsulamiento ni engrosamiento pleural. Por el mediastino anterior se ve ascenso de asas de colon y recto-esternal, sin alteraciones significativas. No observo colecciones mediastínicas. Corazón y vasos de calibre y trayecto normal.
IMPRESIÓN: Derrame pleural bilateral, asociado a condensación atelectásica de lóbulos inferiores sin variación. En el resto del estudio tampoco presenta cambios significativos que consignar.